INFORME DE TC DE TÓRAX
HALLAZGOS: Tráquea y árbol bronquial principal permeable. Pulmones bien insuflados. No se observan imágenes de condensación, neumotórax ni derrame pleural. No se observa derrame pleural. Numerosos linfonodos mediastínicos, algunos mayores de 10 mm. pretraqueales, aorto-pulmonares, prevasculares y paracardiacos. Corazón de tamaño normal. Grandes vasos de calibre y trayecto conservado. Nódulo hipodenso de 19 mm en el lobulo tiroideo izquierdo.
IMPRESIÓN: Adenopatías mediastínicos que pueden corresponder a diseminación neoplásica.